Descripción de hallazgos: Examen con buena opacificación de arteria pulmonar y sus ramas, limitado por artefacto de movimiento respiratorio. No se observan defectos de llene en el árbol arterial pulmonar, compatible con trombos. Tronco de la arteria pulmonar de 26 mm de diámetro, con aumento de calibre de sus ramas principales y leve elongación de la rama derecha. Corazón globalmente aumentado de tamaño. Relación VD/VI menor a 1. No se observa derrame pericárdico. Grandes vasos mediastínicos de calibre normal. Algunas placas ateromatosas calcificadas en arco aórtico, no se identifican formaciones aneurimáticas ni flap de disección. Linfonodos mediastínicos de tamaño normal. Derrame pleural bilateral de moderada cuantía, mayor a izquierda. Tráquea permeable, con algunas secreciones en bronquio lobar inferior derecho y sus ramas segmentarias. Extenso foco de condensación a derecha, que compromete segmento apical y posterior del lóbulo superior, parte del lóbulo medio y todo el lóbulo inferior. Atelectasia y condensación en segmentos basales del lóbulo inferior izquierdo. En la región supraclavicular derecha, se identifica una masa ovalada, bien delimitada, que realza en fase venosa, que mide 33 x 46 mm. Linfonodos cervicales inferiores de hasta 10 mm. Compromiso osteoblástico difuso de todo el esqueleto óseo visible.
Impresión diagnóstica: Examen sin evidencia de tromboembolismo pulmonar. Gran foco de condensación pulmonar derecha, compatible con una neumonia. Derrame pleural bilateral, mayor a izquierda. Extenso compromiso osteoblástico del esqueleto óseo, de aspecto neoplásico. Masa supraclavicular derecha de naturaleza indeterminada, pudiera corresponder a adenopatía. Cardiomegalia.